Hallazgos:
Tráquea y bronquios principales permeables. Opacidades en vidrio esmerilado de predominio perihiliar y en lóbulos superiores mayor a derecha, observando además algunas subpleurales en el lóbulo superior izquierdo. Derrame pleural bilateral de moderada cuantía asociada a atelectasia pasiva de los lóbulos medio e inferiores, con respeto parcial del segmento medial del LID. Superficies pleurales evaluables sin alteraciones. Leve derrame pericárdico. Corazón de tamaño normal. Grandes vasos mediástinico de calibre y trayecto normales. No se observan linfonodos aumentados de tamaño. Tubo traqueal a 48 mm de la carina. Lineas venosas yugular izquierda y subclavia derecha con extremos distales en vena cava superior. Sonda enteral con extremo distal infradiafragmático.

Impresión:
Opacidades en vidrio esmerilado perihiliares y de lóbulos superiores inespecíficas. Moderado derrame pleural bilateral con atelectasia pasiva de los lóbulos medio e inferiores. Derrame pericárdico leve.